TC de tórax

Descripción de hallazgos:
Traquea y bronquios principales permeables. Densidades parcheadas en vidrio esmerilado, asociada a engrosamiento septal, algunos micronódulos centrolobulillares y mosaico de perfusión parcheado en ambos campos pulmonares. Se observa además un patrón reticular intralobulillar, predominantemente subpleural y bibasal, asociado a bronquiolectasias por tracción. No se observan focos de condensación ni nódulos mayores de 3 mm. Vasos mediastínicos de calibre conservado. Calcificaciones parietales aorticas y de arterias coronarias. Crecimiento biauricular. No se observa derrame pericárdico. Linfonodos paratraqueales derechos levemente aumentados de tamaño. Miden hasta 10 mm de diámetro menor. No se observa derrame pleural. Estructura ósea sin hallazgos significativos.

Impresión:
Enfermedad pulmonar difusa con elementos de fibrosis. Considerar como posibilidad diagnóstica neumonitis por hipersensibilidad crónica. Ateromatosis aórtica y coronaria. Crecimiento biauricular.